TC DE TÓRAX
HALLAZGOS: Aorta torácica permeable, no se observa flap de disección, hematoma intramural ni aneurismas, presenta calibre normal en todos los segmentos. Tromcos supraaórticos, tronco celíaco, arteria mesentérica superior y arterias renales permeables. Tronco de la arteria pulmonar y sus ramas principales permeables y de calibre conservado. Corazón de tamaño normal. No se observa derrame pericárdico. No se observaron adenopatías. Líquido pleural laminar bilateral. Vía aérea principal permeable. No se observa focos de condensación ni nódulos de carácter sospechoso. Sin lesiones óseas de carácter agresivo.
IMPRESIÓN: Derrame pleural laminar bilateral.